TC DE TÓRAX

DESCRIPCIÓN DE HALLAZGOS:
Árbol Traqueo-bronquial principal permeable. No se observan imágenes de condensación ni nódulos sospechosos. Finas opacidades lineales en segmentos posteriores de ambos lóbulos inferiores, de aspecto atelectásico. Pericardio fino, sin derrame. Superficies pleurales sin alteraciones. Grandes vasos mediastínicos de calibre y trayecto normales. Corazón de tamaño normal. No se observan adenopatías mediastínicas ni axilares. Tejido tímico en mediastino anterior. Esqueleto torácico sin lesiones destructivas ni infiltrativas evidentes.

IMPRESIÓN:
Examen sin hallazgos patológicos significativos.